Informe de TC de tórax
Hallazgos: Árbol traqueo-bronquial principal permeable. Leve engrosamiento de las paredes bronquiales y dilataciones cilíndricas bronquiales y bronquiolares bilaterales. Opacidades en vidrio esmerilado peribroncovasculares y periféricas asociados a pequeños focos de condensación que comprometen todos los lóbulos pulmonares, de predominio en lóbulos inferiores. Opacidades nodulares en vidrio esmerilado en lóbulo medio. Bandas atelectásicas subsegmentarias en lóbulos inferiores. Leve enfisema paraseptal. Superficies pleurales sin alteraciones. Corazón de tamaño normal. Calcificaciones coronarias y en planos valvulares aórtico y mitral. Leve derrame pericárdico. Grandes vasos mediastínicos permeables y de calibre normal. Elongación de aorta y troncos supraaórticos con extensas placas ateromatosas pricipalmente hipodensas, de contornos irregulares de aspecto ulcerado, de predominio en aorta descendente. Catéter yugular derecho con extremo distal en vena cava superior. No se observan linfonodos mediastínicos aumentados de tamaño. Nódulos tiroideos bilaterales de hasta 7 mm. Esqueleto torácico sin lesiones de aspecto agresivo. Secuelas de fracturas costales anteriores bajas.
Impresión diagnóstica: Neumonía multifocal de patrón indeterminado para COVID-19. Leve enfisema pulmonar. Extensa enfermedad ateromatosa aortocoronaria y supraaórtica, con placas de aspecto inestable en aorta descendente. Esclerosis cálcica valvular mitral y aórtica. Leve derrame pericárdico. Nódulos tiroideos.